TOMOGRAFÍA COMPUTADA DE TÓRAX
HALLAZGOS: Árbol traqueo-bronquial principal permeable. No se observan condensaciones. Se observa nódulo calcificado en segmento posterior de LSD (imagen 118) de 2 mm de diámetro, benigno. Bulas subpleurales en lóbulos superiores sin cambios. Grandes vasos mediastínicos de trayecto y calibre normal. Aorta torácica presenta ateromatosis con zonas parcialmente calcificadas en el arco y segmento descendente, sin cambios significativos. Superficies pleurales y pericardio sin alteraciones. No se identifican linfonodos mediastínicos aumentados de tamaño. Corazón de tamaño normal. Esqueleto torácico sin lesiones infiltrativas evidentes. Leves cambios degenerativos en columna dorsal, sin cambios. Nódulo tiroideo derecho, sin cambios evidentes respecto a estudio previo.
IMPRESIÓN DIAGNÓSTICA: Estudio sin evidencia de diseminación torácica de primario conocido. Ateromatosis aórtica. Nódulo tiroideo derecho sin cambios.